Hallazgos:
Árbol traqueo-bronquial principal permeable. No se observa imágenes de condensación. Nódulo subpleural solido en el segmento posterior del lóbulo superior derecho de 26 mm de diámetro (imagen 53), con bordes bien definidos y gruesas calcificaciones en su interior, que determina leve retracción pleural. En este lóbulo se observa otro nódulo de similares características, bilobulado, de 12 mm (imagen 43) Pequeños nódulo sólidos (3) (imagen 53, 54, 63), todos ellos menores a 4 mm. Pequeño nódulo calcificado benigno, en el segmento lateral basal del lóbulo inferior izquierdo (imagen 109) Pericardio sin alteraciones Corazón de tamaño normal. Presencia de abundante tejido tímico en el mediastino anterior Grandes vasos mediastínicos de trayecto y calibre normales. No se observan linfonodos mediastínicos aumentados de tamaño Esqueleto torácico sin lesiones infiltrativas ni traumaticas

Impresión diagnóstica:
Nódulos pulmonares derechos calcificados cuya naturaleza no es posible precisar. Abundante tejido timico remanente.